TC de tórax

Descripción de hallazgos:
Árbol traqueo-bronquial principal permeable. Tenues opacidades en vidrio esmerilado de distribución periférica en el segmento posterior del lóbulo inferior izquierdo. No se identifican nódulos sospechosos. Superficies pleurales y pericardio sin alteraciones. Corazón de tamaño normal. Grandes vasos mediastínicos de trayecto y calibre normales. No se observan linfonodos mediastínicos mayores a 10 mm Leve espondilosis dorsal. Esqueleto torácico sin lesiones traumáticas ni de aspecto agresivo.

Impresión:
Opacidades en vidrio esmerilado basales izquierdas, de probable origen inflamatorio - Infeccioso. Leve espondilosis dorsal.